Hallazgos:
Tráquea y bronquios principales permeables. Pequeños traqueoceles adyacentes al aspecto posterolateral derecho de la tráquea. Evaluación del parénquima pulmonar limitada por artefacto de movimiento, en este contexto se identifican pequeños focos de condensación en el aspecto declive del segmento apicoposterior y basal del pulmón izquierdo, que impresionan de origen atelectásico. Engrosamiento septal liso difuso de los septos y del plano cisural, de aspecto congestivo. Atelectasia lobar inferior derecha y subsegmentarias basales izquierdas y del lóbulo superior derecho. Moderado derrame pleural derecho, de densidad líquida y que impresiona similar cuantía comparar con estudio previo de abdomen de julio de 2018. Se ha agregado leve derrame pleural izquierdo. No se identifica engrosamiento pleural evidente ni signos de loculación. Pericardio un fino. No se identifican linfonodos mediastínicos mayores de 10 mm. Corazón de tamaño conservado. Esqueleto torácico sin lesiones de aspecto destructivo ni infiltrativo evidentes. Catéter venoso yugular derecho, con extremo distal en vena cava superior. Varices esofágicas. Extensos cambios de aspecto edematoso de las partes blandas de la pared torácica.

Impresión:
Persiste moderado derrame pleural derecho, con atelectasia lobar inferior ipsilateral y subsegmentarias del lóbulo superior derecho. Se ha agregado leve derrame pleural izquierdo. Signos de congestión pulmonar. Cambios edematosos de las partes blandas de la pared torácica.